INFORME DE TC DE TÓRAX

HALLAZGOS:
Árbol traqueobronquial principal permeable. Aumento de grosor del intersticio interlobulillar periférico, reflejando signos de congestión pulmonar. Nódulos de aspecto poligonal en la periferia biliar de ambos campos pulmonares son de hasta 5 mm. Imágenes reticulares subpleurales hacia ambas pases que pudiese estar el contexto de hipoinsuflación. No se observa un foco de condensación ni neumotórax. Superficies pleurales y pericárdica, sin alteraciones. Corazón de tamaño normal. Grandes vasos mediastínicos de calibre y trayecto conservados. Múltiples adenopatías mediastínicas, la de mayor tamaño paratraqueal derecha de hasta 14 mm. Múltiples adenopatías axilares bilaterales, de hasta de 7 mm derecha y de hasta 20 mm izquierda. Adenopatía en la grasa epipericárdica de hasta 8 mm No se observan lesiones traumáticas ni destructivas evidentes.

IMPRESIÓN:
Múltiples adenopatías mediastínicas, axilares y en la grasa epipericárdica. Considerar trastorno linfoproliferativo. Signos de congestión pulmonar. Nódulos pulmonares bilaterales, indeterminados.